TC de tórax
Hallazgos: Árbol traqueal y bronquios lobares permeables, con algunas secreciones que se movilizan en adquisiciones post tos. Masa pulmonar sólida de 39 mm, de contornos espiculados, ubicado en el lóbulo superior derecho, que amputa bronquios subsegmentarios anterior y posterior, con tracción de la cisura mayor. Imagen nodular en vidrio esmerilado de 7 mm ubicado en segmento superior del lóbulo inferior izquierdo. Tres nódulos calcificados, el mayor de ellos de 4 mm ubicado en el segmento posterior del lóbulo superior derecho, de aspecto benigno. No se observa derrame pleural ni neumotórax. Vasos mediastínicos de calibre y trayecto habitual. Ateromatosis cálcica en cayado de aorta y en origen de arteria subclavia izquierda. Imagen densa hiliar izquierda de 11 mm. Linfonodos hiliar derecho de 13 mm y subcarinal de 15 mm. Algunos linfonodos mediastínicos calcificados Corazón de tamaño normal. No se observa derrame pericárdico. Cambios degenerativos de columna dorsal, asociado a áreas escleróticas en cuerpos vertebrales de T3 Y T8.
Impresión: Masa pulmonar sólida de aspecto neoplásico en lóbulo superior derecho asociado a linfonodos hiliar derecho y subcarinal aumentados de tamaño. Nódulo pulmonar en vidrio esmerilado en lóbulo inferior izquierdo, de aspecto inespecífico. Ateromatosis cálcica aórtica y de tronco supraaórtico.